Informe de TC de tórax

Hallazgos:
Insuflación pulmonar adecuada. Persiste el nódulo en el segmento anterior del lóbulo superior izquierdo adyacente a los clips metálicos, sin variaciones . Adyacente a él ha aparecido una lesión nodular de 5 mm El árbol traqueo bronquial principal se observa permeable. Los vasos mediastínicos no presentan alteraciones. Cámaras cardíacas de tamaño normal. No se observa linfonodos mediastínicos aumentados de tamaño.